TC de tórax

Descripción de hallazgos:
Examen algo limitado por artefactos de movimiento. Árbol traqueo-bronquial principal permeable. Múltiples nódulos pulmonares sólidos, bilaterales, espiculados y con halo en vidrio esmerilado, el de mayor tamaño en el segmento basal lateral derecho mide 24 x 18 mm. Vidrio esmerilado bibasal subpleural de predominio a derecha. Leve derrame pleural bilateral. Atelectasia pasiva posterior del LID. Leve derrame pericardico. Corazón de tamaño normal. Defectos de llene central no oclusivos en ramas de arteria pulmonar para el segmento basal lateral y posterior izquierdo del LII. El tronco de la arteria pulmonar mide 23 mm. Relación VD/VI menor a 1. Moderada ateromatosis aortica calcificada. Vasos supra aórticos elongados en sus trayectos. Engrosamiento infiltrativo de baja densidad mal delimitado en el mediastino paratraqueal y subcarinal. Calcificaciones ganglionares subcarinales e hiliares derechas. Esqueleto torácico sin lesiones traumáticas evidentes.

Impresión:
Tromboembolismo pulmonar en algunas ramas segmentarias del LII. Múltiples nódulos pulmonares, probablemente neoplasicos, la presencia de halo en vidrio esmerilado plantea diagnostico diferencial con infección por hongos. Adenopatias mediastinicas infiltrativas sospechosas de neoplasia. Leves derrames pleural bilateral y pericardico.